Informe de TC de tórax

Descripción de hallazgos:
Atelectasia subsegmentaria basal izquierda. No se identifica focos de condensación ni nódulos pulmonares sospechosos. Leve derrame pleural izquierdo. Marcapasos bicameral en región pectoral izquierda con extremo distal de electrodos epicárdicos (4) en ventrículos izquierdo y derecho. Corazón aumentado de tamaño a expensas de dilatación e hipertrofia ventricular izquierda. Leve derrame pericárdico, en contexto postquirúrgico. Grandes vasos mediastínicos de trayecto y calibre normales. Prótesis valvulares aórtica y mitral. Placas de ateroma calcificas en aorta, arterias coronarias y troncos supraaórticos. Adenopatías mediastínicas bilaterales de hasta 13 mm. Esternotomía con suturas de alambre continuas. Leve aumento de atenuación de las partes blandas adyacentes. Leve cantidad de líquido en el mediastino anterior, que también impresiona en contexto postquirúrgico. No se observa colecciones. Esqueleto torácico sin lesiones infiltrativas. Catéter central izquierdo subclavio, con extremo distal en vena cava superior. Quistes renales bilaterales de hasta 20 mm.

Impresión:
Leve derrame pleural izquierdo. Adenopatías mediastínicas bilaterales. Cambios postquirúrgicos mediastínicos en contexto de recambio valvular aórtico reciente. Ateromatosis calcificada aorto-coronaria y de troncos supraaórticos. Dilatación e hipertrofia ventricular izquierda.